Tomografía computada de tórax
Hallazgos: Espacio post neumonectomía ocupado con líquido. Importante ascenso de la cupula frénica derecha y del hígado. Tronco de la arteria pulmonar de calibre dentro de rangos normales. No se observa defectos de llene sugerentes de trombo hasta ramas segmentarias. En el pulmón izquierdo se observa densidades reticulares periféricas asociadas a bronquiolectasias por tracción, lo que sugiere fibrosis, comprometiendo fundamentalmente el lóbulo inferior. También se observa focos parchados de atenuación en vidrio esmerilado en ambos lóbulos y en áreas libres de fibrosis. Abundantes placas calcificadas en las paredes aórticas. En espacio mediastínico prevascular se observa algunos linfonodos que no sobrepasan los 10 mm de diámetro. En mediastino medio también se observa algunos linfonodos menores de 10 mm en el eje menor. Cámaras cardíacas de tamaño normal.
Impresión: Examen negativo para tromboembolismo pulmonar. Imagen sugerente de fibrosis cortical en el pulmón izquierdo, con focos de atenuación en vidrio esmerilado que sugieren un cuadro agudo sobreagregado.